Tomografía computada de tórax
Hallazgos: Vía aérea principal permeable. Algunas bronquiectasias cilíndricas en el lóbulo medio y en el segmento basal posterior del lóbulo inferior izquierdo, con algunos tapones mucosos. Bandas parenquimatosas retráctiles en el lóbulo medio y lóbulo inferior derecho, estas últimas en relación a osteofitos prominentes de la columna vertebral. No se observa focos de condensación ni nódulos de carácter sospechoso. Atelectasia parcial del lóbulo medio. No se observa derrame pleural. Grandes vasos mediastínicos de calibre conservado. Corazón de tamaño normal. No se observa adenopatías. Esqueleto torácico sin lesiones infiltrativas.
Impresión: Algunas bronquiectasias bilaterales. Atelectasia parcial de aspecto crónico del lóbulo medio.